Tomografía computada de tórax
Hallazgos: Árbol traqueo-bronquial principal permeable. Pulmones adecuadamente insuflados, sin imágenes de condensación. Nódulo subsólido de 7 mm en segmento basal lateral del lóbulo inferior derecho (imagen 202, serie 1). Nódulo de 8 mm paracisural derecho (imagen 142). Nódulo de 7 mm en el segmento basal lateral del lóbulo inferior izquierda (imagen 236). Otro nódulo subpleural en el mismo segmento de 6 mm (imagen 210). Otros pequeños nódulos bilaterales de hasta 4 mm. Superficies pleurales y pericardio sin alteraciones. Corazón de tamaño normal. Grandes vasos mediastínicos de trayecto y calibre normales. Adenopatía paratraqueal inferior derecha (4R) de 11 mm en su eje corto. Esqueleto torácico sin lesiones traumáticas ni infiltrativas evidentes. Foco de enostosis en cuerpo vertebral de T4. Implantes mamarios sin signos de complicación. Reservorio en región pectoral derecha con catéter con extremo distal en vena cava superior.
Impresión diagnóstica: Nódulos pulmonares bilaterales de naturaleza indeterminada. Adenopatía paratraqueal inferior derecha, inespecífica.